INFORME DE TC DE TÓRAX

ANTECEDENTES CLÍNICOS:
Pancreato-duodenectomía por Ca de colédoco distal.

HALLAZGOS:
No se observan nódulos pulmonares sospechosos. Nódulo calcificado de aspecto benigno en el segmento lateral del lóbulo medio. Escasas densidades lineales periféricas aspecto residual en las bases pulmonares, sin cambios significativos con respecto a examen previo. Tráquea y bronquios principales permeables. No se observa linfonodos mediastínicos aumentado de tamaño. Grandes vasos mediastínicos de trayecto y calibre normales. Lesión de la trama media 30 mm. Corazón de tamaño normal. Pericardio fino.